TC DE TÓRAX
HALLAZGOS: Se logra adecuado contraste a nivel de arteria pulmonar y ramas segmentarias. No se observan defectos de llene sugerentes de trombos. Arteria pulmonar a nivel de la bifurcación de calibre normal. Cámaras cardiacas de tamaño normal, sin desviación de septo y con relación VD/VI menor a 1. Grandes vasos mediastínicos de trayecto y calibre normal. En fases tardías se observan vasos cervicales permeables sin signos de trombosis. Placas ateromatosas aorto coronarias calcificadas. Árbol tráqueo-bronquial principal permeable. Pulmones bien insuflados, sin imágenes de condensación ni nódulos sospechosos. A nivel del segmento posterior del LSD se observa imágenes micronodulares de ubicación centrilobulillar y con distribución en árbol en brote asociado a leve aumento del grosor de las paredes de los bronquios segmentarios. Bronquiectasias varicosas en lóbulo medio y en segmento superior de LII asociado a bandas lineales de aspecto cicatricial, de mayor cuantía que en examen del 2012. No se observa derrame pleural. No se observa linfonodos mediastínicos aumentados de tamaño. Linfonodo sub aórtico calcificado. Catéter venoso subclavio izquierdo con extremo distal en vena cava superior. No se observan lesiones óseas destructivas.
IMPRESIÓN: Examen negativo para tromboembolismo pulmonar. Bronquiectasias en lóbulo medio y segmento superior del LII. Ateromatosis aorto coronaria. Los hallazgos descritos a nivel del LSD pueden estar en el contracto de una bronquiolitis de probable origen infeccioso.